TC DE TÓRAX

HALLAZGOS:
Examen con artefactos de movimiento respiratorio, lo que deteriora la calidad de la imagen. Tráquea y bronquios principales permeables. Pulmones no presentan condensaciones ni nódulos sospechosos. Engrosamiento lineal simétrico y bilateral de los septos interlobulillares , las cisuras, y el intersticio peribroncovascular, consistente con edema pulmonar. Superficies pleurales conservadas, sin derrame pleural. No se observa linfonodos mediastínicos aumentados de tamaño. Grandes vasos mediastínicos de calibre y trayecto conservado. Nódulos tiroideos pequeños bilaterales. Esqueleto torácico sin lesiones infiltrativas.

IMPRESIÓN DIAGNÓSTICA:
Signos de edema pulmonar.